TC de tórax
Hallazgos: Vía aérea principal permeable. Traqueostomía, bien posicionada. Hipoinsuflación pulmonar. No se observa focos de condensación categóricos ni nódulos sospechosos. Opacidades parenquimatosas y en banda bilaterales de aspecto atelectásico. Pericardio y superficies pleurales sin alteraciones. Corazón de tamaño conservado. Calcificaciones coronarias. El tronco de la arteria pulmonar mide 30 mm. Aorta torácica de calibre normal, con algunas calcificaciones parietales. No identifico linfonodos mediastínicos aumentados de tamaño. Persiste el área con densidad hemática mediastínica prevascular izquierda, adyacente al arco aórtico, de similar tamaño, mide 37 x 22 mm en el plano axial. Presenta un pequeño plano de clivaje adiposo con el arco y discreta extensión hacia el origen de los troncos supraaórticos. No se observa neumomediastino. Esqueleto torácico sin lesiones de carácter agresivo. Sonda enteral avanzada a abdomen. Catéter epicutáneo izquierdo con extremo distal vena yugular izquierda, en situación anómala. Catéter venoso central yugular izquierdo con extremo en vena cava superior. Nódulos mamarios derechos de hasta 15 mm.
Impresión diagnóstica: Colección hemática mediastínica izquierda, sin variación significativa. Catéter epicutáneo izquierdo en ubicación anómala.